Hallazgos: Árbol traqueobronquial principal permeable. Pequeños nódulos pulmonares de hasta 4 mm (al menos 4), el mayor de ellos en el LII. No se observan imágenes de condensación. Superficies pleurales y pericardio sin alteraciones. Grandes vasos mediastínicos de calibre y trayecto normales. Corazón de tamaño normal. No se observan linfonodos mediastínicos aumentados de tamaño. Esqueleto torácico sin lesiones traumáticas ni destructivas.
Impresión: Pequeños nódulos pulmonares bilaterales, con mayor probabilidad un hallazgo benigno.